Tomografía computada de tórax

Descripción de hallazgos:
Árbol tráqueo bronquial principal permeable. El parénquima pulmonar se ve numerosos nódulos en la mayoría de pequeño, los de mayor tamaño corresponden a un nódulo en vidrio esmerilado de 6,6 mm periférico en el segmento basal lateral del lóbulo inferior derecho, nódulo subpleural con densidad mixta parcialmente en vidrio esmerilado, subpleural del segmento basal posterior del lóbulo inferior derecho y un segmento 5.2 mm basal lateral del lóbulo inferior izquierdo y uno de 6.6 mm basal medial del lóbulo inferior derecho. En el mediastino no se ve adenopatías. Aorta y arteria pulmonar de calibre normal, numerosos linfonodos calcificados subcarinales. Corazón de tamaño normal, área de reemplazo adiposo antero septal sugerente de secuelas de infarto al miocardio. Derrame pericardico laminar. No observo derrame pleural.

Impresión diagnóstica:
Múltiples nódulos pulmonares bilaterales que en el contexto clínico más probablemente corresponden a localizaciones secundarias. Secuelas de infarto.